INFORME DE TC DE TÓRAX

HALLAZGOS:
Tráquea y bronquios principales permeables. La valoración del parénquima pulmonar limitada por artefacto de movimiento y adquisición en espiración. En estas condiciones se reconoce atelectasia pasiva basal posterior bilateral, opacidades densamente calcificadas en el lóbulo superior izquierdo, de aspecto residual. No observo derrame pleural. Aorta torácica presenta calcificación de los velos, y parietal. La arteria pulmonar tiene un calibre de 33 mm. El corazón es de tamaño normal. No observo derrame pericárdico. Significativa elevación del hemidiafragma derecho.

IMPRESIÓN DIAGNÓSTICA:
Atelectasia pasiva bi basal. Granuloma calcificado lóbulo superior izquierdo. Signos de hipertensión pulmonar. Signos de estenosis de la válvula aórtica y ateromatosis de la aorta torácica.